TC de tórax

Antecedentes clínicos de artritis reumatoide. Hallazgos. Tráquea y bronquios de calibre normal, permeables. Engrosamiento bronquial bilateral. Engrosamiento intersticial perilobulillar periférico de predominio en las bases, con aisladas bronquiolectasias por tracción en la base, sin panalización, con algunas áreas de retículo y vidrio esmerilado de la misma distribución. Trazas de enfisema pulmonar. No se identifica áreas de condensación ni lesiones nodulares pulmonares sospechosas. Tenue patrón de atenuación en mosaico en los lóbulos superiores. No hay evidencias de derrame pleural. Corazón de tamaño normal. Leve derrame pericárdico. Arteria pulmonar de calibre normal. Aorta de calibre y trayecto normal, con placas de ateroma parcialmente calcificadas y en troncos vasculares supraaórticos. No se identifica adenopatías en mediastino. No se identifica lesiones óseas.

Impresión:
Enfermedad pulmonar intersticial difusa con mínima fibrosis, con patrón indeterminado. Trazas de enfisema pulmonar. Leve derrame pericárdico. Ateromatosis aórtica y de troncos vasculares supraaórticos.